TC de tórax

Hallazgos:
Tráquea y bronquios principales permeables. Opacidades en vidrio esmerilado y reticulares de todos los lóbulos pulmonares, de distribución peribroncovascular y subpleural, con pequeños focos de consolidación periféricos en el segmento anterior del lóbulo superior izquierdo y segmento basal posterior del lóbulo inferior derecho. Algunas se asocian a escasas imágenes de bronquiolectasias por tracción. Placa pleural calcificada derecho de 8 mm y engrosamiento pleural focal izquierdo con calcificaciones focales de 18 mm x 8 mm Corazón de tamaño normal. Pericardio fino. Grandes vasos mediastínicos de trayecto y calibre normal. Leve ateromatosis aórtica. Adenopatía paratraqueal derecha, mide 11 mm. Esqueleto tóracico sin lesiones traumáticas ni destructivas. Colecistolitiasis.

Impresión:
Opacidades reticulares y en vidrio esmerilado compatibles con neumonía COVID. Escasas imagenes de bronquiolectasias por tracción que pueden traducir fenómenos de fibrosis residual (no es posible predecir su evolución con este método). Engrosamiento pleural focal izquierdo, inespecífico. Adenopatía paratraqueal derecha. Ateromatosis aórtica.